Hallazgos:
Tubo de traqueostomía con extremo distal a 27 mm de la carina. Parénquima pulmonar de volumen y arquitectura conservados, No se observan focos de condensación, ni nódulos sospechosos. Tenues opacidades nodulares en vidrio esmerilado en el segmento superior del lóbulo inferior izquierdo. No se observa derrame ni engrosamientos pleurales. Corazón de tamaño normal. Grandes vasos del mediastino de calibre normal. Catéter venoso central yugular derecho, con extremo distal en aurícula derecha. Neumomediastino anterior de escasa cuantía. No se observan adenopatías mediastínicas. No se demostró lesiones óseas destructivas en el esqueleto torácico. Enfisema de partes blandas de la pared torácica y supraclavicular derechos. Sonda enteral avanzada al abdomen.

Impresión diagnóstica:
Tenues opacidades nodulares en vidrio esmerilado del lóbulo inferior izquierdo, probablemente de origen inflamatorio - infeccioso. Leve neumomediastino.